INFORME DE TC DE TÓRAX

DESCRIPCIÓN DE HALLAZGOS:
Se logra adecuado contraste a nivel de arteria pulmonar y ramas segmentarias. No se observan defectos de llenado sugerentes de trombos. Arteria pulmonar a nivel de la bifurcación de calibre normal. Grandes vasos mediastínicos de trayecto y calibre normales. Cámaras cardiacas de tamaño normal, sin desviación de septo y con relación VD/VI menor a 1. Árbol tráqueo-bronquial principal permeable. Tubo endotraqueal a 58 mm de la carina. Atelectasia del segmento posterior del lóbulo superior derecho y de segmentos basal posterior y lateral del lóbulo inferior izquierdo. Opacidad en vidrio esmerilado en lóbulo superior derecho, inespecífico. No se observa derrame pleural. No se observa linfonodos mediastínicos aumentados de tamaño.

IMPRESIÓN DIAGNÓSTICA:
Examen negativo para tromboembolismo pulmonar. Opacidades en vidrio esmerilado del lóbulo superior derecho. Atelectasias bilaterales.